Tomografía computada de tórax
Hallazgos: Árbol traqueo-bronquial principal permeable, con algunas secreciones endobronquiales. Parénquima pulmonar sin imágenes de condensación. Opacidad nodular en LII de 5 mm. Mínimo enfisema paraseptal biapical. Corazón de tamaño normal. No se observa derrame pericárdico. Aumento de calibre de la porción tubular de la aorta de hasta 43 mm. Ateromatosis parietal con algunas calcificaciones aisladas de la aorta descendente distal. Tronco de la artería pulmonar de 28 mm de diámetro. No se observan linfonodos mediastínicos aumentados de tamaño. Adenopatías axilares izquierdas de hasta 16 mm. Pequeña hernia hiatal por deslizamiento No se observa derrame pleural. Fractura antigua del proceso transverso de L1 Divertículos de las porciones visibles del colon.
Impresión: Leve enfisema pulmonar. Nódulo pulmonar izquierdo de naturaleza indeterminada. Leve dilatación de la aorta ascendente. Adenopatías axilares izquierdas. Pequeña hernia hiatal por deslizamiento.